Informe de TC de tórax
Descripción de hallazgos: Daño hepático crónico, screening de hepatocarcinoma, adenopatía cervical en estudio. Hallazgos. Vía aérea principal permeable, con algunas secreciones en bronquios principales. No se observa focos de condensación ni nódulos. Tampoco derrame pleural. Banda parenquimatosa cicatricial en el segmento superior del lóbulo inferior izquierdo. Pequeño nódulo calcificado basal izquierdo, benigno. Grandes vasos mediastínicos permeables y de calibre normal. Placas de ateroma calcificadas en aorta. Pequeños nódulos tiroideos hipodensos. Corazón de tamaño normal, no se observa derrame pericárdico. Várices periesofágicas. Sin lesiones óseas de carácter agresivo.
Impresión: Ateromatosis aórtica. Varices periesofágicas.